TC de tórax

Descripción de hallazgos:
Árbol traqueo-bronquial principal permeable. Engrosamiento difuso de las paredes bronquiales. Enfisema predominantemente centrolobulillar de similar magnitud. Nódulos pulmonares conocidos, sin cambios. No han aparecido otros nódulos pulmonares. Superficie pleural y pericardio sin alteraciones. Corazón de tamaño conservado. Calcificación de arterias coronarias sin cambios significativos. Grandes vasos mediastínicos de trayecto normal. Persiste estable los aumentos de diámetros de la aorta ascendente (40 mm) y del tronco de la arteria pulmonar (32 mm). Escasa calcificaciones del arco aórtico. No se observan linfonodos mediastínicos aumentado de tamaño. No se observan lesiones óseas traumáticas ni destructivas. Imagen quística renal izquierda de 5 cm, presente estudio previo.

Impresión:
Sin cambios significativos respecto a estudio previo.